Descripción de hallazgos: Tráquea y bronquios permeables. Se observan nódulos en los segmentos: Anterior del lóbulo inferior derecho: dos nódulos de 2 mm. Lateral del lóbulo inferior derecho: dos nódulos de 4 y 5 mm. Anterior del lóbulo superior izquierdo: 3 mm. Lingular superior: 4 mm. Antero medial del lóbulo inferior izquierdo: 2 mm. Superficies pleurales normales. La aorta descendente mide 34 mm y descendente 24 mm. El tronco de la arteria pulmonar principal mide 23 mm. Corazón de tamaño normal. Pericardio sin alteración. Placas de ateromas, algunas de ellas calcificadas en cayado aórtico y aorta descendente. Cálculos vesiculares de hasta 3 cm, parcialmente calcificados. Nódulo tiroideo derecho de 11 mm.
Impresión: Nódulos pulmonares bilaterales de naturaleza indeterminada. Ateroesclerosis aórtica. Colelitiasis. Nódulo tiroideo derecho.